Tomografía computada de tórax

Descripción de hallazgos:
Árbol tráqueo-bronquial principal permeable. Múltiples nódulos pulmonares bilaterales menores de 5 mm, sin cambios significativos. No se observa imágenes de condensación. Superficies pleurales y pericardio sin alteraciones. Corazón de tamaño normal. Grandes vasos mediastínicos de trayecto y calibre normales. No se identifica linfonodos mediastínicos aumentados de tamaño. Esqueleto torácico sin lesiones infiltrativas evidentes.

Impresión:
Nódulos pulmonares bilaterales, sin cambios significativos con respecto a estudio previo.